Tomografía computada de tórax
Descripción de hallazgos: Tráquea y bronquios permeables y de calibre conservado. En la región periférica del pulmón derecho, adyacente a la parte más alta de la cisura mayor, se observa una malformación vascular que conecta la circulación pulmonar con la sistémica a través de arterias intercostales en este mismo nivel, las cuales se observan moderadamente dilatadas. La rama de la arteria pulmonar que participa en esta malformación es la superior para el lóbulo inferior. No se observan focos de condensación ni nódulos. No se observa derrame pleural. Grandes vasos de calibre normal. Corazón de tamaño normal. No se observan linfonodos hiliares o mediastínicos aumentados de tamaño. Estructura ósea normal. No se observan procesos expansivos en la pared torácica.
Impresión: Malformación vascular en hemitórax derecho. No se observan otros hallazgos.